TOMOGRAFÍA COMPUTADA DE TÓRAX
HALLAZGOS: Vía aérea principal permeable, con engrosamiento difuso de las paredes bronquiales. No se observa imágenes de condensación. Masa en segmento medial del lóbulo medio, mide 37 mm versus 41 mm en estudio previo (imagen 208). Masa de segmento basal posterior del lóbulo inferior derecho mide 29 mm versus 31 mm en estudio previo (imagen 261 ) . Nódulo alargado del segmento superior del lóbulo inferior derecho mide 14 mm, sin variación significativa (imagen 147). Persisten algunas opacidades nodulares en vidrio esmerilado bilaterales y otras quísticas, sin cambios significativos. Leve enfisema pulmonar centrolobulillar. No se observa derrame pleural. Pericardio sin alteraciones. Grandes vasos mediastínicos de calibre y trayecto conservados. Placas de ateroma predominantemente hipodensas en aorta descendente. Corazón de tamaño normal. Calcificaciones coronarias. Nódulos tiroideos hipodensos a izquierda de hasta 7 mm. No se observa linfonodos mediastínicos mayores de 10 mm. Adenopatías retropectorales y axilar izquierda de 12 mm. Esqueleto torácico sin lesiones destructivas. Calcificación puntiforme subcutánea superficial en la región pectoral derecha, inespecífica.
IMPRESIÓN: Masas pulmonares que han disminuido de tamaño. Adenopatías retropectorales y axilar izquierda, sin cambios. Leve enfisema pulmonar. Ateromatosis aortocoronaria. Nódulos tiroideos izquierdos.